TC DE TÓRAX
HALLAZGOS: Árbol traqueo-bronquial principal permeable, con leve engrosamiento bronquial bilateral difuso. Pulmones adecuadamente insuflados, sin imágenes de condensación ni nódulos. Superficies pleurales y pericardio sin alteraciones. Corazón de tamaño normal. Grandes vasos mediastínicos de trayecto y calibre normales. No se observan linfonodos mediastínicos aumentados de tamaño. Esqueleto torácico sin lesiones infiltrativas. Calcificaciones puntiformes mamarias a derecha. Glándula tiroides levemente aumentada de tamaño y de parénquima heterogéneo.
IMPRESIÓN: Examen sin evidencias de diseminación torácica de primario conocido.